Tomografía computada de tórax

Hallazgos:
Examen técnicamente adecuado, con buena opacificación de la arteria pulmonar y sus ramas principales. No se observan defectos de llene en el árbol arterial pulmonar compatibles con trombos. Tronco de la arteria pulmonar de 33 mm de diámetro. Cámaras cardiacas aumentadas de tamaño, con relación VD/VI < 1. Grandes vasos mediastínicos de disposición normal.. No se observan linfonodos mediastínicos aumentados de tamaño. Moderado derrame pericardio Leve derrame pleural bilateral mayor a derecha asociado a pequeños focos de condensación atelectasica Árbol traqueo-bronquial principal permeable. Pulmones adecuadamente insuflados, sin imágenes de condensación ni nódulos sospechosos. Esqueleto torácico sin lesiones, con espondilosis incipiente Ingurgitación de las venas hepáticas, como signos de insuficiencia cardiaca.

Impresión:
Examen sin evidencias de tromboembolismo pulmonar Signos de hipertensión pulmonar.Cardiomegalia. Moderado derrame pericardico y leve pleural bilateral